TC de tórax
Hallazgos: Aorta de trayecto y calibre normales. No se observa imagen de hematoma intramural, desgarro medio intimal ni ulcera penetrante. Escasas placas calcificadas en aorta descendente y vasos supraaórticos. Leve dilatación del tronco de la arteria pulmonar. No se observa imágenes sugerentes de trombo en ramas centrales. Placa calcificada aorto ostial en relación al tronco coronario izquierdo, de significación no evaluable en este estudio no dirigido. En la pared lateral del ventrículo izquierdo se observa una fina hipodensidada subendocárdica que puede guardar relación con un evento isquémico. Imagen nodular hipodensa en el apex del VI, sospechosa de trombo. Traquea y bronquios principales permeables. Pulmones hipoinsuflados. Formaciones quísticas periféricas y algunas zonas de fibrosis cortical. Gran hernia hiatal, con ascenso del estómago y parte del colon transverso.
Impresión diagnóstica: Sin evidencias de sindrome aórtico agudo. Placa aorto ostial en tronco coronario izquierdo de significacion incierta. Hipodensidad subendocárdica en pared lateral del VI sospechosa de evento isquémico y probable trombo en el apex del VI. Enfermedad pulmonar quística y zonas de fibrosis cortical, compatibles con enfermedad pulmonar secundaria a enfermedad de base (Sjogren).